DESCRIPCIÓN DE HALLAZGOS: Nódulo de 4 mm. de diámetro en el segmento basal antero-medial del lóbulo inferior izquierdo que no estaba presente en examen previo No se observa otras imágenes nodulares. El árbol tráqueo bronquial principal se observa permeable. Las estructuras vasculares mediastínicas no presentan alteraciones. No se observa linfonodos mediastínicos aumentados de tamaño. Cámaras cardíacas de tamaño normal.